TC de tórax

Hallazgos:
Árbol traqueo-bronquial principal permeable. Han aparecido múltiples opacidades nodulares en vidrio esmerilado de predominio periférico peribronquiolar en todos los lóbulos, de bordes mal definidos, asociadas a pequeños focos de condensación periféricos y subpleurales en lóbulos inferiores de hasta 15 mm. Los pequeños nódulos descritos en informe previo no se encontraron y el nódulo sólido del LII se corresponde con foco de vidrio esmerilado en este estudio. Leve enfisema pulmonar paraseptal. Superficies pleurales y pericardio sin alteraciones. Corazón de tamaño normal. Grandes vasos mediastínicos de trayecto y calibre normales. No se observa linfonodos mediastínicos aumentados de tamaño. No se observa lesiones óseas destructivas. Engrosamiento focal de baja densidad del plano dermo-epidérmico en la región pectoral superior derecha de aproximadamente 33 mm de longitud x 11 mm de espesor y leve engrosamiento del plano cutáneo de la región pectoral izquierda. Algunos linfonodos axilares bilaterales menores de 10 mm aunque de morfología redondeada y con aumento de densidad del tejido adiposo adyacente. No se observa colecciones líquidas.

Impresión:
Nódulos pulmonares bilaterales, de aspecto inflamatorio, pudieran traducir algún proceso crónico tipo BALT o neumonia organizada o ser de origen infeccioso. Linfadenitis axilar bilateral, mayor a derecha. Engrosamientos cutáneos pectorales bilaterales, mayor a derecha, inespecíficos. Leve enfisema pulmonar.